INFORME DE TC DE TÓRAX

HALLAZGOS:
Aorta de calibre normal y permeable, con placas de ateroma calcificadas. También se encuentran permeables sus ramas principales. No se observa flap de disección. Tronco de la arteria pulmonar adecuadamente contrastado y permeable, mide aprox. 22 mm. No se observan defectos de llene sugerentes de trombo en sus ramas principales ni segmentarias. Corazón de tamaño normal. No se observan trombos intracavitarios. Árbol tráqueo-bronquial principal permeable. Pulmones bien insuflados, sin sombras de condensación ni nódulos. No se observa derrame pleural. No se observa linfonodos mediastínicos aumentados de tamaño. Quistes hepáticos de aspecto simple, el mayor de ellos en el segmento VI, de 36 mm.

IMPRESIÓN DIAGNÓSTICA:
Examen negativo para disección aórtica. Ateromatosis aórtica.